Informe de TC de tórax
Hallazgos: Obliteración del bronquio para el lóbulo superior derecho y del lóbulo medio, persistiendo área densa correspondiente a atelectasia del lóbulo superior derecho asociado a bronquiectasias y algunas imágenes de densidad cálcica, que impresiona en contexto de neumonitis actínica. Bronquiectasias varicosas de los bronquios segmentarios del lóbulo medio y para el segmento anterior del lóbulo superior izquierdo y lingulares. Enfisema centrolobulillar bilateral con imágenes aéreas de hasta 29 mm en el segmento lateral del lóbulo medio. Imágenes de relleno alveolar y vidrio esmerilado en el lóbulo inferior izquierdo y língula asociado a imágenes quísticas de contenido aéreo y pared engrosada de predominio en segmentos basal posterior y lateral del lóbulo inferior izquierdo. Persiste la zona retráctil del segmento superior del lóbulo inferior derecho, sin cambios significativos. Atelectasias subsegmentarias bibasales. Superficies pleurales y pericardio sin alteraciones. Corazón de tamaño normal. Grandes vasos mediastínicos de trayecto y calibre normales. Ateromatosis cálcica aórtica y de vasos supraaórticos. Aumento de calibre, mide hasta 46 mm, y desplazamiento a derecha de esófago toráxico en su porción superior, en relación a alteración del lóbulo superior derecho descrita previamente. No se observan linfonodos mediastínicos aumentados de tamaño. Acuñamiento anterior del cuerpo vertebral de T8.
Impresión diagnóstica: Opacidades en vidrio esmerilado y de relleno alveolar en el lóbulo inferior izquierdo y língula que impresionan en contexto de patología inflamatoria-infecciosa. Enfisema centrolobulillar de mayor cuantía que en examen previo. Atelectasia del lóbulo superior derecho que impresiona secundario a neumonitis actínica. Aumento de calibre de esófago toráxico. Ateromatosis aórtica y de vasos supraaórticos. Fractura por aplastamiento de cuerpo vertebral T8.